TC de tórax
Hallazgos: Se obtuvo buena representación del tronco y las ramas de la arteria pulmonar. Defecto de llene parcial compatible con trombo en bifurcación de arteria pulmonar derecha hacia el lobulo medio e inferior, extendiendose hacia ramas segmentarias de ambos lobulos. Calibre del tronco de la arteria pulmonar normal, alcanza 1,8 cm. La relación entre el diámetro del ventrículo derecho y el ventrículo izquierdo es menor a 1. No se observa derrame pericárdico ni derrame pleural. pacidad en forma de cuña del segmento lateral basal del lobulo inferior izquierdo. El calibre de las arterias bronquiales se encuentra dentro de lo normal. No se identifica derrame pleural ni neumotórax. No se identifican linfonodos mediastínicos aumentados de tamaño.
Impresión: TEP que compromete rama interlobar derecha, del lobulo medio y de ramas para los segmentos basales del lobulo inferior derecho.